INFORME DE TC DE TÓRAX
HALLAZGOS: Examen muy limitado por artefacto de movimiento e hipoinsuflación pulmonar. Árbol tráqueo-bronquial principal permeable. Grandes vasos mediastínicos de trayecto y calibre normal. El tronco de la arteria pulmonar mide 25 mm de diámetro transverso. Aorta con presencia de algunas placas ateromatosas calcicas. No se observan masas pulmonares sin sombras de condensación. Se identifican 3 nódulos calcificados en segmento superior del LII. Se identifican opacidades en vidrio esmerilado, densidades reticulares pulmonares periféricas, de dudosa interpretación por las limitantes técnicas mencionadas. Leve derrame pleural bilateral. No se observa linfonodos mediastínicos aumentados de tamaño. Corazón aumentado de tamaño.
IMPRESIÓN DIAGNÓSTICA: Nodulos del segmento superior del LII de características benignas. Leve derrame pleural bilateral.